TC de tórax

Hallazgos:
Árbol tráqueo-bronquial principal permeable. Grandes vasos mediastínicos de trayecto y calibre normal. Escaso enfisema centrilobulillar bilateral. No se observa derrame pleural. Placa pleural calcificada de 7 mm en segmento apical de lóbulo superior derecho. No se observa adenopatías mediastínicas. Corazón de tamaño normal. No se observan lesiones óseas torácicas traumáticas o destructivas.

Impresión diagnóstica:
Examen sin hallazgos de diseminación torácica de patología de base. Enfisema pulmonar bilateral leve.